Tomografía computada de tórax
Antecedentes clínicos Disnea en estudio. Insuficiencia cardíaca descompensada. Observación tromboembolismo pulmonar. Hallazgos Artefacto de movimiento e hipoinsuflación. Se logra adecuada opacificación del tronco de la arteria pulmonar y de sus ramas hasta el nivel segmentario, en este contexto no se identifican defectos de llene categóricos sugerentes de trombos. Menor representación del árbol arterial pulmonar de ramas subsegmentarias, que impresiona por artefactos de flujo. Relación VD /VI menor de 1. Leve dilatación de ambas aurículas. Calcificaciones en vasos coronarios. Severa calcificación en el plano del anillo mitral. Tronco de la arteria pulmonar levemente dilatado, mide 30 mm, con relación arteria pulmonar/ aorta menor de 1. Pericardio con mínima cantidad de líquido, sin calcificaciones. Aorta torácica de calibre normal en todos sus segmentos, presenta moderada ateromatosis mixta. Tronco vasculares supraaórticos permeables y de configuración habitual, con algunas placas ateromatosas calcificadas. Pequeñas adenopatías paratraqueales bilaterales de hasta 13 mm, inespecíficas. Leve a moderado derrame pleural bilateral, con densidad líquida y sin signos de loculación. Se asocia a atelectasia casi completa del lóbulo inferior izquierdo y subsegmentarias en lóbulo inferior derecho. También se identifican bandas atelectásicas en lóbulo medio y língula. Árbol traqueo-bronquial principal permeable. Foco de relleno alveolar peribronquial central en lóbulo superior derecho y otras tenues opacidades en vidrio en la periferia del lóbulo superior izquierdo. Se asocia engrosamiento septal y del plano cisural. Esqueleto torácico sin lesiones agresivas evidentes. Cambios degenerativos en columna dorsal.
Impresión: Examen sin evidencias de tromboembolismo pulmonar central. Signos de edema pulmonar con opacidades de relleno alveolar y en vidrio esmerilado que impresionan ser más probablemente de origen congestivo que inflamatorio infeccioso. Leve dilatación biauricular. Ateromatosis aortocoronaria y de troncos supraaórticos. Calcificaciones en el plano del anillo mitral. Leve a moderado derrame pleural bilateral con atelectasias en lóbulos inferiores.